Descripción de hallazgos: Artefacto de movimiento respiratorio que limita la calidad del estudio sin embargo con suficiente opacificación de la arteria pulmonar y sus ramas. Defectos de llene centrales hipodensos bilaterales, asociado a mayor calibre de las arterias, compatible con trombos agudos. Comprometen arterias pulmonar superior derecho, segmento lateral del lóbulo medio, segmentarias superior, basales posterior y lateral del lóbulo inferior derecho, así como segmentaria lingular superior izquierdo. Tronco de la arteria pulmonar de 30 mm de diámetro. Cámaras cardiacas de tamaño conservado, con relación VD/VI < 1. Aorta de calibre normal, levemente elongada, con placa ateroma parcialmente calcificada en aorta descendente. Elongación de tronco vasculares supraaórticos, de calibres normales. Adenopatías subaórticas, paraórticas, epipericárdicas, en cadena mamaria interna izquierda y cervicales inferiores, de hasta 18 mm. Adenopatía parcialmente calcificada de 18mm subcarinal. Linfonodo de 8mm hiliar derecho. Mínimo derrame pleural derecho. Moderado derrame pleural izquierdo, con densidad líquida, sin signos de loculación. Árbol traqueo-bronquial principal permeable. Algunas secreciones traqueales. Ascenso diafragmatico. Foco de condensación peribroncovascular en el lóbulo medio asociado a vidrio esmerilado y leve engrosamiento intersticial. Atelectasias de los segmentos basales del lóbulo inferior izquierdo. No se observan nódulos sospechosos. Hernia del hiato por deslizamiento. No se observan lesiones óseas destructivas. Espondilosis dorsal. Severa ascitis.
Impresión diagnóstica: Tromboembolismo pulmonar agudo bilateral. Aumento del calibre de la arteria pulmonar que puede traducir fenómenos de hipertensión pulmonar. No hay signos de sobrecarga ventricular derecha. Foco condensante en el lóbulo medio que probablemente corresponda a infarto pulmonar con área hemorrágica periférica. Se sugiere controlar. Derrame pleural bilateral mayor a izquierda. Adenopatías mediastínicas y en menor medida cervicales inferiores. Ascenso diafragmático asociado a importante ascitis. Pequeña hernia hiatal.